Tomografía computada de tórax

Descripción de hallazgos:
Árbol tráqueo-bronquial principal permeable. Grandes vasos mediastínicos de trayecto y calibre normales. Condensación atelectásica en segmentos basales del lóbulo inferior derecho. Derrame pleural derecho residual . Por su disposición impresiona loculado. Drenaje pleural derecho el cual guarda relación con el componente posterior del derrame, no asi con los loculos anteriores. Derrame pleural izquierdo laminar, no encapsulado. Via venosa subclavia derecha con extremo distal em vena cava superior. Corazón de tamaño normal.

Impresión:
Derrame pleural derecho residual loculado. Drenaje pleural derecho que probablemente drena solo parte de este derrame.